TOMOGRAFÍA COMPUTADA DE TÓRAX

HALLAZGOS:
Árbol traqueo bronquial principal permeable. En el parénquima pulmonar se observa escasas imágenes quísticas de forma irregular, aproximadamente 5, cuyo diámetro fluctúa entre los 3 y los 8 mm, de paredes finas. No observo enfisema pulmonar. No observo áreas de condensación ni signos de fibrosis. No hay evidente derrame pleural. En el mediastino no se observa adenopatías, las estructuras vasculares mediastínicas son de calibre normal. En particular las arterias bronquiales son finas. Corazón de tamaño normal, no hay alteraciones pericárdicas. Cabe consignar que en los cortes que incluyen abdomen hay una cantidad laminar de líquido perirrenal izquierdo, con densidad que indica componente hemático.

IMPRESIÓN:
Escasas lesiones quísticas pulmonares, si bien inespecíficas pudieran corresponder a manifestación de histiocitosis. Hematoma laminar perirrenal izquierdo.